Tomografía computada de tórax
Descripción de hallazgos: Árbol tráqueo-bronquial principal permeable. Grandes vasos mediastínicos de trayecto y calibre normal. Placas cálcicas marginales en región sinusal, aorta ascendente, en el origen de la subclavia izquierda, arco aórtico y aorta descendente. Pulmones sin imágenes de condensación ni nódulos sospechosos. No se observa derrame pleural. No se observa linfonodos mediastínicos aumentados de tamaño. Corazón de tamaño normal. Calcificaciones en arterias coronarias. Laminar derrame pericárdico. No se observa lesiones óseas destructivas.
Impresión: Ateromatosis cálcica aortocoronaria. Laminar derrame pericárdico.